Hallazgos: Artefacto por movimiento respiratorio, que disminuye la calidad de imagen. Vía aérea principal permeable, de paredes engrosadas e irregulares de forma difusa. Impactaciones mucosas de la vía aérea periférica de los lóbulos inferiores. Bronquiectasias cilíndricas aisladas en el segmento basal posterior del lóbulo inferior izquierdo. No se observa focos de condensación ni nódulos pulmonares de morfología sospechosa. Patrón de atenuación en mosaico pulmonar bilateral, con menor calibre de las estructuras vasculares en las áreas hipodensas. Leve enfisema pulmonar paraseptal y trazas de enfisema centroacinar. No se observa derrame pleural. Grandes vasos mediastínicos de calibre normal. Corazón de tamaño conservado, no se observa derrame pericárdico. Calcificaciones en arterias coronarias. Linfonodos mediastínicos normales. Cuerpo óseo corticado adyacente a la apófisis espinosa de T1, pudiera ser secuelar traumático. No se observa lesiones óseas destructivas. Cálculos calcificados en el lumen vesicular.
Impresión diagnóstica: Signos de enfermedad de la vía aérea, con bronquiectasias aisladas y elementos sugerentes de bronquiolitis constrictiva. Enfisema pulmonar. Ateromatosis coronaria. Colelitiasis.